Tomografía computada de tórax
Hallazgos: Árbol traqueobronquial principal permeable. Numerosos nódulos pulmonares bilaterales pequeños, rodeado de vidrio esmerilado. Se aprecia uno de mayor tamaño no visible estudio previo, mide 10 mm, en el segmento superior del lóbulo inferior izquierdo. No se observa derrame pleural. Corazón de tamaño normal. Pericardio sin alteraciones. Grandes vasos mediastínicos de trayecto y calibre normales. No se observa linfonodos mediastínicos aumentados de tamaño. No se aprecia lesiones óseas traumáticas ni destructivas. Leves cambio degenerativo de la columna vertebral dorsal.
Impresión: Lesiones nodulares rodeadas de vidrio esmerilado.